Descripción de hallazgos:
Vía aérea principal permeable. Leve engrosamiento de las paredes bronquiales. Trazas de enfisema centroacinar. No se observa imágenes de condensación ni nódulos sospechosos. Pequeños nódulos calcificados bilaterales, benignos. No se identifica derrame pleural ni pericárdico. Corazón de tamaño normal. Disminución de grosor y leve dilatación del ápex del VI. Ateromatosis cálcica de vasos coronarios. Grandes vasos mediastínicos de calibre normal, permeables. El tronco de la arteria pulmonar mide 28 mm. Adenopatías hiliares derechas de 16 mm. No se identifica lesiones óseas de aspecto infiltrativo. Algunas lesiones escleróticas en los cuerpos vertebrales de la columna dorsal superior, de características no agresivas. Secuelas de fracturas costales derechas. Engrosamiento parietal del esófago en el tercio medio y distal. Várices periesofágicas. Nódulo tiroideo izquierdo calcificado.

Impresión:
Ateromatosis coronaria. Adenopatías hiliares derechas.